Tomografía computada de tórax
Hallazgos: Árbol tráqueo-bronquial principal permeable. Grandes vasos mediastínicos de trayecto y calibre normal. Algunos fenómenos hipoventilatorios en el aspecto posterior de ambos hemitórax. Pequeños focos densos en ambos ápices pulmonares que pueden corresponder a cicatrices fibrosas. No se observa sombras de condensación. No se observa derrame pleural. Linfonodos mediastínicos normales. Vía venosa central subclavia derecha con extremo en vena cava superior. Corazón de tamaño normal. Los segmentos visibles del abdomen muestran signos de esteatosis hepática y colelitiasis.
Impresión: Examen sin hallazgos patológicos significativos a nivel del tórax. Esteatosis hepática. Colelitiasis.